Tomografía computada de tórax
Hallazgos: Artefacto de movimiento, que degrada la calidad de la imagen. Vía aérea principal permeable. Numerosas opacidades de relleno alveolar, la mayoría de morfología nodular, asociadas a áreas en vidrio esmerilado bilaterales de distribución en parche, confluentes en língula y lóbulo superior izquierdo. Imagen quística redondeada de 7 mm en el segmento superior del lóbulo inferior izquierdo. Nódulo calcificado subpleural izquierdo en el receso costofrénico de aproximadamente 6 mm. No se observa neumotórax. Derrame pleural laminar derecho. Aorta de calibre y trayecto normales. El tronco de la arteria pulmonar mide 37 mm. Corazón aumentado de tamaño, con crecimiento de cavidades derechas. Leve derrame pericárdico. Linfonodos mediastínicos e hiliares de tamaño normal. Catéter venoso yugular derecho con extremo insinuado en aurícula derecha. Pequeñas hernias diafragmáticas posteriores con contenido adiposo.
Impresión: Opacidades de relleno alveolar y en vidrio esmerilado parcheadas bilaterales que pueden estar en contexto de neumonia viral. Aumento de calibre del tronco de la arteria pulmonar. Cardiomegalia con crecimiento de cavidades derechas. Derrame pleural laminar derecho y leve derrame pericárdico.